INFORME DE TC DE TÓRAX

ANTECEDENTES CLÍNICOS:
Neoplasia anal.

HALLAZGOS:
Vía aérea permeable. No se observan focos de condensación ni nódulos sospechosos. Banda atelectásica en el segmento medial del lóbulo medio. Leve retículo subpleural bilateral. No se observa derrame pleural. Aorta previa de trayecto y calibre conservado. Arteria pulmonar de calibre normal. Corazón normal. Linfonodos hiliares y mediastínicos normales. Esófago de grosor conservado. Tiroides aumentada de volumen con nódulos de hasta 9 mm. Cambios degenerativos de columna dorsal. Nódulo suprarrenal izquierdo de 28 mm, no caracterizable con este estudio.

IMPRESIÓN DIAGNÓSTICA:
Examen sin evidencia de diseminación en el tórax. Leve retículo subpleural bilateral que sugiere una enfermedad intersticial inicial. Bocio nodular.